Descripción de hallazgos:
Vía aérea principal permeable. Secreción traqueal en la carina. Fino retículo periférico bilateral. Ya no se aprecia derrame pleural ni pericárdico. Tampoco se identifica imágenes de condensación. Nódulo sólido de 4 mm en el segmento basal posterior del LII (imagen 198). Otros nódulos sólidos pulmonares bilaterales, todos menores a 4 mm, la mayoría calcificados, benignos. Corazón de tamaño normal. Grandes vasos mediastínicos de trayecto y calibre conservados. Leve dilatación de arterias bronquiales hasta 3 mm. Algunos linfonodos hiliares derechos de hasta 5 mm. No se observa adenopatías según criterio de tamaño. No se identifica lesiones óseas traumáticas ni destructivas evidentes. Cambios degenerativos de la columna vertebral. Reservorio de quimioterapia en región pectoral derecha, con extremo distal de catéter en vena cava superior. Pequeños nódulos hipodensos tiroideos. Nódulo ovalado bien delimitado intramuscular en la pared costal inferior derecha, con densidad tejido adiposo, de 57 mm, posiblemente lipoma.

Impresión:
Resolución del derrame pleural y pericárdico. Pequeño nódulo pulmonar del lóbulo inferior izquierdo, de naturaleza indeterminada. Fino retículo periférico bilateral, pudiera corresponder a enfermedad pulmonar difusa inicial. Pequeños nódulos tiroideos. Leve dilatación de arterias bronquiales.